Informe de TC de tórax
Hallazgos: Tráquea y bronquios permeables, de calibre conservado. No se observa engrosamientos nodulares ni procesos expansivos. Disminución de volumen del lóbulo medio con irregularidad y disminución de calibre, sin embargo no se observa una masa endobronquial. No se observan focos de condensación ni nódulos mayores de 4 mm. No se observa derrame pleural. Grandes vasos de trayecto normal. La aorta ascendente mide 3,8 y la descendente 2,6 cm. El tronco de la arteria pulmonar principal mide 2,8 cm. Corazón de tamaño normal. Pericardio sin alteraciones. Linfonodos hiliares y mediastínicos de tamaño normal.
Impresión diagnóstica: Sin evidencias de tumor traqueal. Disminución de volumen del lóbulo medio.